Tomografía computada de tórax

Hallazgos:
Tráquea y bronquios principales permeables, secreciones adosadas al lumen del bronquio derecho, que se movilizan con la maniobra de tos. Pulmones parcialmente insuflados, engrosamiento liso de los septos interlobulillares en lóbulos inferiores. Mínimo enfisema paraseptal. No observo áreas de condensación. Derrame pleural bilateral, moderado a izquierda y laminar a derecha, asociado a atelectasia pasiva del pulmón adyacente. Derrame pericárdico de leve cuantía. Corazón aumentado de tamaño en forma global, calcificación severa de vasos coronarios y de aorta torácica. Adenopatías paratraqueales y subcarinales de hasta 10 mm no confluentes. En imágenes de abdomen superior se observa lesión lipomatosa de 7 cm en antro gástrico, así como leve ascitis.

Impresión diagnóstica:
Cardiomegalia, signos de edema pulmonar intersticial. Derrame pleural bilateral mayor a izquierda. Derrame pericárdico. Leve ascitis. Ateromatosis cálcica aórtica y coronaria. Voluminosa lesión gástrica que impresiona como un lipoma.